INFORME DE TC DE TÓRAX
ANTECEDENTES CLÍNICOS: Control neoplasia gástrica etapa IV. Neoplasia de mama derecha operada el año 2007. Comparación: TC de 20/05/2019.
HALLAZGOS: Tráquea y bronquios permeables. No se observan focos de condensación o nódulos sospechosos. Superficies pleurales normales. Corazón y grandes vasos sin cambios. Vía venosa sin cambios. Linfonodos hiliares y mediastínicos normales. Linfonodos cervicales inferiores y axilares sin alteraciones. Prótesis mamaria bilateral. Mastectomía derecha. Pequeños nódulos tiroideos sin variaciones. Persiste el compromiso óseo esclerótico difuso de similar característica que en estudio previo.
IMPRESIÓN: Compromiso óseo esclerótico difuso sin cambios.